Informe de TC de tórax

Descripción de hallazgos:
Se compara con TAC previo del 13.10.2009. Han aparecido tenues opacidades focales en vidrio esmerilado y de distintos tamaños, distribuidas en todos los lóbulos pulmonares. No se observa focos de condensación. No se observa derrame pleural. Árbol traqueobronquial principal permeable. Cámaras cardíacas de tamaño normal. No se observa linfonodos mediastínicos mayores de 10 mm de diámetro en el eje menor.